Hallazgos: Adecuada concentración del medio de contraste en tronco de arteria pulmonar y sus ramas segmentarias, sin imágenes endoluminales sugerentes de trombo. Aorta y vasos supra aórticos de calibre conservado y permeables. El tronco de la arteria pulmonar mide 21 mm. Cavidades cardíacas sin alteraciones. No se observan linfonodos mediastínicos aumentados de tamaño. Esófago intratorácico sin alteraciones. Parénquima pulmonar de adecuada densidad. No se observa condensaciones. Pequeñas atelectásias lineales bibasales. Algunas pequenas bronquiolectasias bibasales, posteriores, escasas.
Impresión diagnóstica: Examen sin evidencias de tromboembolismo pulmonar.